Descripción de hallazgos: Corazón de tamaño normal. No se observa derrame pericárdico. Calcificaciones en relación a arterias coronarias. Aorta y arteria pulmonar de calibre normal. Linfonodos mediastínicos paratraqueales de hasta 10 mm. Traquea y bronquios principales permeables. Tubo de traqueotomía bien posicionado. Pulmones hipoinsuflados, con ascenso del hemidiafragma derecho. Signos de enfisema pulmonar, asociado a bronquiectasias por tracción que predominan en el lóbulo superior y lóbulo medio. Atelectasia global del lobulo medio y segmentarias en lobulo inferior derecho. Moderado derrame pleural derecho y leve derrame pleural izquierda.